Tomografía computada de tórax
Hallazgos: Raíz aórtica: La válvula aórtica de morfología tricúspide, con extensa calcificación y engrosamiento de sus velos. Calcio Score valvular aórtico de 1390 UA. Dimensiones del anillo aórtico (mm): - Diámetros: 23,8 x 19,4 - Área: 3,48mm² - Perímetro: 6,81 Algunas calcificaciones protruyen hacia el tracto de salida del VI, menores de 3 mm. Restantes medidas de la raíz y aorta ascendente - Senos de Valsalva: 27,3 x 27,4 x 27,6mm . - Unión sino-tubular: 24 x 26 mm. - Aorta ascendente: 31mm. - Aorta descendente: 22mm. - Distancia tronco izquierdo - anillo : 12,8 mm - Distancia coronaria derecha - anillo: 13,2 mm Ángulo mejor proyección de trabajo: RAO 3° CAUD 6° Aorta torácica: Segmentos de la aorta torácica de calibre normal, sin estenosis significativas. Presenta leve calcificación en aorta ascendente, moderada en el arco y en aorta descendente, sin estenosis significativas. Troncos vasculares supraaórticos de origen convencional, con algunas placas ateromatosas mixtas sin estenosis significativas. Las medidas aproximadas son: Arco aórtico 23 mm, aorta torácica 23 mm, a nivel del diafragma 20 mm. Grado de calcificación: Moderado. Aorta abdominal: Aorta abdominal de calibre normal en todos sus segmentos, con leve ateromatosis calcificada, que no determinan estenosis significativas. No se identifica imágenes sugerentes de disección ni de hematomas intramurales. Las medidas aproximadas son: aorta abdominal suprarrenal 18 mm y aorta abdominal infrarrenal 13mm. Tronco celíaco y arteria mesentérica superior permeables, con algunas placas cálcicas en sus orígenes, sin determinar estenosis significativas. Arterias renales permeables, con placas parietales cálcicas en el ostium. La arteria renal derecha presenta una placa de mayor tamaño, con estenosis menor de 50%. Ejes ilíaca - femorales: Arterias ilíacas diámetro mínimo (mm.) Derecha Iliaca común : 8,0 Iliaca externa : 4,8 Femoral común : 5,8 Izquierda Iliaca común : 8,2 Iliaca externa : 4,8 Femoral común : 5,1 Arterias ilíacas grado de calcificación: Derecha Iliaca común : leve Iliaca externa : nula Femoral común : nula Izquierda Iliaca común : leve Iliaca externa : nula Femoral común : nula Arterias ilíacas tortuosidad: Derecha Iliaca común : leve Iliaca externa : leve Femoral común : leve Izquierda Iliaca común : leve Iliaca externa : leve Femoral común : leve Accesos subclavios: Derecho: Leve tortuosidad, con placas ateromatosas mixtas. Presenta una placa que determina una leve estenosis, donde muestra su diámetro mínimo de 4,8 mm. Izquierdo: Leve tortuosidad y algunas placas calcificadas en su origen, sin estenosis significativa, con un diámetro mínimo de 5,1 mm. Otros hallazgos: Leve dilatación de la aurícula izquierda, mide 29,2 cm2. Resto de estudio torácico sin variaciones significativas. Signo de daño hepático crónico. Colecistolitiasis. Vástago en el fémur derecho.
Impresión diagnóstica: Accesos vasculares iliofemorales de amplitud que impresionan insuficientes (diámetros menores de 5 mm en ambas arterias ilíacas externas). Acceso vascular subclavio izquierdo de amplitud límite suficiente (diámetro mínimo 5,1 mm). Enfermedad ateromatosa coronaria. Ateromatosis aórtica y de sus ramas supraaórticas y abdominales, sin identificar estenosis significativas.